Tomografía computada de tórax

Hallazgos:
Vía aérea principal permeable. Ascenso diafragmático derecho. Disminución de volumen del pulmón derecho, con atelectasia parcial del lóbulo medio y lóbulo inferior y desplazamiento del corazón hacia la izquierda. No se observa focos de condensación ni derrame pleural. No se observa nódulos pulmonares mayores de 4 mm. Grandes vasos mediastínicos permeables y de calibre conservado. Corazón de tamaño normal. Reservorio subcutáneo pectoral derecho con catéter con extremo distal en insinuado ventrículo derecho. La masa paratraqueal inferior derecha actualmente mide 31 x 14 mm (medía 16 x 33 mm) y determina discreta disminución de calibre del bronquio fuente derecho. Esqueleto torácico sin lesiones infiltrativas.

Impresión:
Leve disminución de tamaño de la masa mediastínica paratraqueal inferior derecha. Resto sin cambios significativos.